Tomografía computada de tórax

Descripción de hallazgos:
Árbol traqueo-bronquial principal permeable. Tubo endotraqueal con su extremo distal a 10 mm de la carina. Focos de condensación bilaterales en los lóbulos inferiores y en las porciones dependientes de los lóbulos superiores, asociado a engrosamiento de septos interlobulillares mayor en el LSD y engrosamiento bilateral del intersticio peribroncovascular. Leve derrame pleural bilateral. Corazón de tamaño normal. No se observa derrame pericárdico. Grandes vasos mediastínicos de trayecto y calibre normales. Adenopatía paratraqueal inferior derecha de 15 mm. Sonda enteral avanzada hacia el abdomen. Persistencia del realce de los riñones con medio de contraste de exámenes previos. Esqueleto torácico sin lesiones.

Impresión:
Focos de condensación pulmonar bilaterales asociado a engrosamiento del intersticio axial y periférico, hallazgos inespecíficos que pueden presentarse en el contexto de un SDRA. Leve derrame pleural bilateral. Signos de falla renal aguda.